Informe de TC de tórax

Hallazgos:
Tráquea y bronquios permeables, sin cambios inflamatorios, de calibre normales. Parénquima pulmonar de estructura conservada, sin focos de condensación, áreas de aumento de atenuación en vidrio esmerilado ni nódulos. No se observa derrame pleural. Grandes vasos mediastínicos de trayecto y calibre conservado. Placas de ateroma en la pared de arterias coronarias. Corazón de tamaño normal. Pericardio sin alteraciones. Linfonodos hiliares y mediastínicos de tamaño normal.

Impresión:
Examen sin hallazgos sugerentes de recidiva pulmonar de su enfermedad.